ANTECEDENTES: Cuantificar derrame pleural derecho, para evaluar abordaje Qx. derrame pericardico severo. No se dispone de amperio 25-6-19
DESCRIPCIÓN DE HALLAZGOS: Traquea y bronquios principales permeables. Disminución de calibre del bronquio para el lóbulo inferior derecho por ocupación y compresión de éste por masa adyacente, oclusión de los segmentarios basales, sin cambios. Oclusión del bronquio del lóbulo superior derecho con atelectasia prácticamente completa de dicho lóbulo, que no era evidente en estudio previo. Múltiples nódulos y masas pulmonares bilaterales de distribución predominantemente peribroncovascular, sin cambios significativos. La masa de mayor tamaño mide 57 mm y se encuentra en relación a los segmentos basales del lóbulo inferior derecho (imagen 175). Leve derrame pleural derecho loculado , asociado a nódulos y masas pleurales. Derrame pleural izquierdo laminar. Corazón de tamaño normal. Moderado derrame pericárdico, de hasta 16 mm de diámetro hacia anterior (tiene una densidad promedio de 18 UH). El tronco arteria pulmonar está dilatado, mide 32 mm. Aorta torácica permeable y de calibre conservado. Adenopatías mediastínicas multicompartimentales de similar tamaño al estudio previo Resto sin cambios
IMPRESIÓN: Control de neoplasia diseminada avanzada, leve derrame pleural derecho neoplásico, mínimo derrame pleural izquierdo. Respecto a tomografía previa se ha producido oclusión del bronquio del lóbulo superior derecho, con atelectasia lobar consecutiva, persisten las oclusiones en segmentos basales del lóbulo inferior derecho.